TC de tórax

Hallazgos:
Tráquea y bronquios principales permeables. Persiste sin cambios el nódulo sólido poligonal de 2 mm del segmento basal anterior del LID, con aspecto de linfonodo intrapulmonar. Ha aparecido un nódulo de 3 mm en la língula (imagen 149). No se observa derrame pleural. Corazón de tamaño normal. Persiste la imagen conocida que corresponde a un drenaje venoso pulmonar anómalo parcial del lóbulo superior derecho al aspecto posterolateral de la vena cava superior. La arteria pulmonar mide 24 mm. Se han resuelto las imágenes de trombos en la circulación pulmonar. Aorta de trayecto y calibre conservado. No se identifican adenopatías hiliares, mediastínicas ni axilares. Esqueleto óseo visible sin alteraciones traumáticas ni destructivas. Catéter de quimioterapia con reservorio sobre pectoral mayor derecho con extremo distal en vena cava superior. Pequeños nódulos mamarios bilaterales con calcificación excéntrica. HALLAZGOS: Aparición de un pequeño nódulo en la língula. Resolución de los signos de tromboembolismo pulmonar.